Hallazgos: Se logra adecuado contraste a nivel de arteria pulmonar y ramas segmentarias. Hay modreado artefacto de movimiento respiratorio. No se observan defectos de llene sugerentes de trombos. Arteria pulmonar a nivel de la bifurcación de calibre normal. Mide 27 mm de diámetro. Cámaras cardiacas de tamaño normal, sin desviación de septo y con relación VD/VI menor a 1. Árbol tráqueo-bronquial principal permeable. Vena ácigos de calibre aumentado, mide 13 mm. Vena cava inferior no visualizada. Calcificaciones parietales aorticas. Enfermedad pulmonar difusa caracterizada por densidad en vidrio esmerilado y reticular predominantemente en lóbulos medio, inferiores y segmento lingular, axial y periférica, asociada a bronquiectasias cilindricas y bronquielectasias por traccion. Panalizacion focal en lobulo medio. No se observa derrame pleural. No se observa linfonodos mediastínicos aumentados de tamaño. Dilatacion difusa del esófago.
Impresión: Examen negativo para tromboembolismo pulmonar. Enfermedad pulmonar difusa con elementos de fibrosis, de patrón no consistente con UIP.